INFORME DE TC DE TÓRAX

HALLAZGOS:
Tráquea y bronquios principales permeables. Pequeños focos de condensación y algunos en vidrio esmerilado localización predominante periférica, con mayor compromiso del lóbulo superior derecho, zonas medias y algo menor en ambas bases pulmonares. El foco de condensación de mayor tamaño del segmento anterior del LSD se asocia a dilatación bronquial. Pequeña bronquiectasia y foco de condensación - atelectasia en segmento basal medial del lóbulo inferior derecho. Bandas atelectásicas bibasales. No se identifican nódulos pulmonares de aspecto sospechoso. Nódulo calcificado de 4 mm basal derecho, benigno. Pericardio sin derrame. Superficies pleurales sin alteraciones. Grandes vasos mediastínicos de calibre y trayecto conservados. Tronco de la arteria pulmonar de 26 mm. Placas ateromatosas calcificadas en el arco aórtico. Tronco vasculares supraaórticos permeables y de calibre conservado, algo elongados. Como variante anatómica la carótida común izquierda nace del tronco arterioso braquiocefálico. Corazón de tamaño normal. No se observan linfonodos mediastínicos mayores de 10 mm. Esqueleto torácico sin lesiones agresivas evidentes. Algunas pequeñas imágenes de aspecto cistoídeas en cuerpos vertebrales, inespecíficas. Incidentalmente se observa engrosamiento parietal de aspecto neoplásico del fondo vesicular.

IMPRESIÓN DIAGNÓSTICA:
Focos de condensación de distribución periférica, inespecíficos. Considerar dentro de las posibilidades neumonía organizada (COP). Parece poco probable de origen neoplásico. Leve ateromatosis aórtica.